Tomografía computada de tórax

Hallazgos:
Leve neumotórax derecho, con un espesor que no supera los 10mm, de distribución homogénea en la cavidad pleural derecha. Pulmones regularmente expandidos con atelectasia pasiva parcial de ambos lóbulos inferiores mayor a derecha. Pequeña imagen sugerente de una bula subpleural en el vértice pulmonar derecho, no mayor de 5 mm. Nódulo de 3 mm subpleural en segmento ápico posterior del lóbulo superior izquierdo. Corazón y vasos de calibre y trayecto normales. No observo derrame pleural ni pericárdico, Drenaje pleural intercostal derecho con extremo distal dirigido hacia el vértice.